Tomografía computada de tórax
Hallazgos: Vía aérea central principal permeable, con escasas secreciones en bronquio fuente derecho. Engrosamiento difuso de los bronquios. Lóbulo de la vena ácigos como variante anatómica. Numerosas opacidades en vidrio esmerilado asociado a engrosamiento de los septos y retículo. También se aprecian algunos nódulos centrolobulillares bilaterales de distribución predominante peribronquial, algo mayor en campo pulmonar derecho. Nódulos pulmonares sólidos subpleural basal posterior y lateral derechos de 13 y 6 mm respectivamente. Otro nódulo sólido de 7 mm y de bordes irregulares en lóbulo superior derecho (imagen 104). Atelectasias basales izquierdas subsegmentarias y leve derrame pleural ipsilateral. Corazón aumentado de tamaño con crecimiento de cavidades izquierdas, particularmente de la aurícula. Marcapasos unicameral en región pectorales izquierda, con electrodo con extremo distal en VD. Pericardio fino, sin derrame. Dilatación del tronco arterial pulmonar, que mide 33 mm. Aorta torácica de calibre conservado, con escasas calcificaciones en el arco aórtico. Troncos vasculares supraaórticos de configuración habitual y permeables. Como variante anatómica la arteria vertebral izquierda nace el arco aórtico. Linfonodos mediastínicos e hiliares menores de 10 mm. Esqueleto torácico sin lesiones agresivas evidentes. Fractura con aplastamiento de la plataforma superior de un cuerpo lumbar alto. Cambios degenerativos en columna dorsal. Secuelas de fracturas de arcos costales izquierdos. Aumento difuso de la atenuación del celular subcutáneo de la pared toracoabdominal, aspecto edematoso.
Impresión diagnóstica: Opacidades centrolobulillares y en vidrio esmerilado bilaterales de posible origen inflamatorio infeccioso. Pudieran también traducir congestión pulmonar. Nódulos pulmonares derechos de naturaleza indeterminada. Derrame pleural izquierdo leve. Cardiomegalia, con dilatación severa de la aurícula derecha. Dilatación del tronco arterial pulmonar. Ateromatosis aórtica. Cambios edematosos de la pared toracoabdominal.